Tomografía computada de tórax

Descripción de hallazgos:
Árbol tráqueo-bronquial principal permeable. No se observa imágenes de condensación. Pequeño nódulo de 3 mm en el segmento posterior del lóbulo superior derecho (imagen 96). Leve engrosamiento intersticial en segmento basal posterior derecho, inespecífico. Atelectasias subsegmentarias en lóbulo medio y lingular. Superficies pleurales y pericardio sin alteraciones. Corazón de tamaño normal. Grandes vasos mediastínicos de calibre y trayecto normales. No se observa linfonodos mediastínicos aumentados de tamaño. Leve acuñamiento de cuerpo vertebral L1. Nódulos tiroideos hipodensos en lóbulo izquierdo. Lesión focal hepática en segmento VI, parcialmente calcificada compatible con quiste hidatídico, de 50 mm. Masa hipervascular del polo inferior del riñón derecho de aproximadamente 46 mm, concordante con diagnóstico de referencia. Pequeños nódulos hipodensos en el cuerpo pancreático de hasta 5 mm, inespecíficos.

Impresión:
Pequeño nódulo pulmonar de lóbulo superior derecho de naturaleza indeterminada. Pequeños nódulos tiroideos izquierdos. Acuñamiento vertebral de L1.